Descripción de hallazgos:
Árbol tráqueo-bronquial principal permeable. Grandes vasos mediastínicos permeables, de trayecto y calibre normal. Aorta ascendente mide 32 mm, descendente mide 23 mm y tronco de arteria pulmonar mide 24 mm. Pulmones bien insuflados, sin imágenes de condensación ni nódulos. No se observa derrame pleural. No se observa linfonodos mediastínicos aumentados de tamaño. Múltiples linfonodos axilares, cervicales inferiores bilaterales, el mayor de 18 mm en axila derecha. Corazón de tamaño normal.

Impresión:
Adenopatías axilares, infraclaviculares y cervicales inferiores bilaterales.